Hallazgos:
Tráquea y bronquios principales permeables. Nódulo de 6 mm en lóbulo superior izquierdo (imagen 60), ya presente en tomografía disponible de año 2010. No observo nódulos pulmonares sospechosos. Aorta y arteria pulmonar de calibre normales, moderada calcificación del arco aórtico y arterias coronarias. No se demostró adenopatías en mediastino. No observo lesiones destructivas del esqueleto torácico.

Impresión:
Sin evidencia de diseminación torácica. Nódulo pulmonar izquierdo de comportamiento benigno (estable por más de 2 años). Ateromatosis aortocoronaria.